TOMOGRAFÍA COMPUTADA DE TÓRAX

HALLAZGOS:
Árbol tráqueo-bronquial principal permeable. No se observa imágenes de condensación. Han aparecido múltiples nódulos pulmonares (más de 30) distribuidos aleatoriamente en el parénquima, miden hasta 8 mm (imagen 99) y otros pequeños nódulos estaban presentes han aumentado de tamaño, modo de ejemplo, un nódulo del segmento apical del lóbulo superior derecho aumento de 2 a 4 mm. No se observa derrame pleural. Corazón de tamaño normal. Pericardio sin alteraciones. Grandes vasos mediastínicos de trayecto y calibre normal. No se observa linfonodos mediastínicos aumentados de tamaño. Esqueleto sin lesiones infiltrativas. Reservorio de quimioterapia en pared torácica derecha con catéter con extremo distal en aurícula derecha.

IMPRESIÓN DIAGNÓSTICA:
Nódulos pulmonares bilaterales compatibles con implantes secundarios.